Informe de TC de tórax

Hallazgos:
Tráquea y bronquios principales permeables, de calibre normal. Parénquima pulmonar de estructura normal sin focos de condensación. Discreta alteración reticular fina periferica asociada a algunas bronquilectasias. Se identifican algunos nódulos de 4 y 3 mm ubicados en lóbulos superiores. Atelectasia paramediastinica con calcificaciones del LSI, posiblemente cicatricial. No se observa derrame pleural. Grandes vasos de trayecto normal. La raiz aortica mide: annulus: 19 mm, senos: 32 mm, union sinotubular: 27 mm. La aorta ascendente mide 35 mm y la descendente 27 mm. No hay calcificación de aorta ascendente. Se observan placas de ateroma calcificadas en arco aórtico y arteria aorta descendente. El tronco de la arteria pulmonar mide 27 mm. Corazón aumentado de tamaño, pericardio sin alteraciones. Linfonodos mediastínicos, hiliares y parietales normales.

Impresión:
Nódulos pulmonares inespecíficos. Cardiomegalia. Ateromatosis y esclerosis valvular aórtica.